Tomografía computada de tórax

Descripción de hallazgos:
Examen técnicamente adecuado, con correcta opacificación de la arteria pulmonar y sus ramas. Defecto de llene central en la rama derecha de la arteria pulmonar con extensión a las ramas segmentarias para los lóbulos medio e inferior derecho. Tronco de la arteria pulmonar de 32 mm de diámetro. Aumento de tamaño cardíaco a expensas de ambas aurículas, con rectificación del septo interventricular con relación VD/VI < 1. No se observa derrame ni engrosamiento pericárdico. Grandes vasos mediastínicos sin alteraciones. Acentuada ateromatosis mixta aórtica. No se observan linfonodos hiliares ni mediastínicos aumentados de tamaño. Pulmones levemente hipoinsuflados. Árbol traqueobronquial principal permeable. Atelectasias subsegmentarias en ambos lóbulos inferiores. No se observan focos de condensación. No se observan nódulos mayores de 5 mm. No se observa derrame pleural ni neumotórax. Pequeña hernia de Bochdalek posterior izquierda, con contenido adiposo. Nódulo tiroideo hipodenso derecho de 6 mm. Cambios degenerativos de la columna dorsolumbar. Lesión hipodensa de 10 mm en el lóbulo caudado, impresiona un quiste.

Impresión diagnóstica:
Tromboembolismo pulmonar agudo en arteria pulmonar derecha y ramas segmentarias para los lóbulos medio e inferior derecho, sin signos categóricos de sobrecarga. Dilatación del tronco de la arteria pulmonar, lo que puede reflejar hipertensión pulmonar. Cardiomegalia. Atelectasia subsegmentaria bibasales. Ateromatosis mixta aórtica. Nódulo tiroideo derecho. Hernia de Bochdalek izquierda. Posible quiste hepático.